Hallazgos:
Árbol traqueo-bronquial principal permeable. Pulmones sin imágenes de condensación. Pequeño linfonodo cisural, mide 5 mm (imagen 121). Superficies pleurales y pericardio sin alteraciones. Corazón de tamaño normal. Grandes vasos mediastínicos de trayecto y calibre normales. No se observan linfonodos mediastínicos aumentados de tamaño. Espondilosis dorsal multisegmentaria, sin lesiones óseas destructivas.

Impresión:
Sin evidencia de diseminación torácica.